TOMOGRAFÍA COMPUTADA DE TÓRAX

HALLAZGOS:
Árbol traqueobronquial principal permeable. Engrosamiento de paredes bronquiales más acentuado en el LID. Extenso aumento atenuación en vidrio esmerilado en el lóbulo inferior derecho que compromete los segmentos basales con algunas imágenes de relleno alveolar peribronquiales y periféricas, que se acompaña de engrosamiento septal liso y opacidades lineales irregulares. Mantiene algunas áreas de respeto lobulillar parcialmente En los demás lóbulos se observan áreas parcheadas de vidrio esmerilado y engrosamiento de paredes bronquiales Pequeña cicatriz parenquimatosa en el segmento posterior del LSD. Superficies pleurales y pericardio sin alteraciones. Corazón de tamaño normal. Grandes vasos mediastínicos de calibre y trayecto conservado. Placas calcificadas en arterias coronarias, aorta torácica y abdominal, vasos supraórticos, ramas del tronco celiaco y mesentérica superior. No se observan adenopatías mediastínicas. Linfonodos cervicales inferiores y axilares normales. Sin lesiones de aspecto infiltrativo en esqueleto torácico. Cambios degenerativos de columna dorsoslumbar.

IMPRESIÓN:
Extenso vidrio esmerilado de predominio en el LID que pudiese tener etiología infecciosa, sin embargo no es posible descartar otras patologías, por lo que se sugiere controlar dentro de 4 a 6 semanas. Atromatosis aortocoronaria.